Tomografía computada de tórax
Hallazgos: Árbol traqueo-bronquial principal permeable. Condensación de aspecto atelectasico del segmento basal lateral y anterior del LID, cabe consignar de derecha a opacidad no estaba presente en tomografía del 23 de diciembre, y correspondía a una opacidad heterogénea en la tomografía del 31 de diciembre. No observo nódulos mayores de 5 mm. Bandas atelectásicas en ambos lóbulos inferiores. No observo derrame pleural. Pericardio sin alteraciones. Corazón de tamaño normal. Grandes vasos mediastínicos de trayecto y calibre normal. El tronco de la arteria pulmonar mide 23 mm. No se observan linfonodos mediastínicos aumentados de tamaño. Esqueleto torácico sin lesiones. Hallazgos: Condensación de aspecto atelectasico del LID, de aparición reciente, por sus características y evolución posiblemente corresponde a infarto pulmonar.